Hallazgos: Marcapaso en región pectoral izquierda con electrodos con extremos distales en aurícula y ventrículo derecho. Aorta torácica permeable en todos sus segmentos. No se observa flap de disección, hematomas intramural ni cambios inflamatorios perivasculares. Origen de los troncos supraaórticos y arterias coronarias es normal, con calcificaciones coronarias. La región sinusal aórtica mide hasta 41 mm, en la unión sinotubular 32 mm y la aorta ascendente 36 mm. El cayado aórtico mide 28 mm en la aorta descendente proximal 27 mm. Tronco de la arteria pulmonar de 24 mm de diámetro. Corazón de tamaño normal. No se observa derrame pericárdico. No se observan adenopatías mediastínicas ni hiliares mayores de 10 mm. Superficies pleurales sin alteraciones. Árbol traqueo-bronquial principal permeable. No se observan focos de condensación. Granuloma parcialmente calcificado de 6 mm en el segmento apical del LSI. No se identifican nódulos sospechosos. Atelectasia cicatricial parcial del lóbulo superior derecho asociado a leve dilatación bronquial. Esófago: hernia hiatal. Finas opacidades reticulares de predominio bibasales. Estructura ósea sin lesiones. Partes blandas de la pared torácica sin hallazgos.
Impresión: Leve dilatación de la raíz aórtica. Atelectasia cicatricial parcial del lóbulo superior derecho.